Informe de TC de tórax
Hallazgos: Árbol tráqueo-bronquial principal permeable. Masa pulmonar central del lóbulo inferior derecho, de 40 mm, que comprime el bronquio lobar inferior derecho, y rodea la vena pulmonar inferior, marginada por opacidades de en vidrio esmerilado. Múltiples nódulos pulmonares de 5 a 10 mm bilaterales distribuidos al azar. En región cervical inferior izquierda se identifica masa del lóbulo izquierdo tiroideo, redondeada, se extiende al mediastino, tiene realce heterogéneo, mide 44 x 51 mm en sus diámetros mayores y contacta en su aspecto superior al cartílago tiroides ipsilateral, desplaza y comprime parcialmente a la traquea hacia el lado contralateral. El lóbulo tiroideo derecho presenta nódulo hipodenso de 3 mm. Grandes vasos mediastínicos de trayecto y calibre normal, permeables. Leve derrame pleural derecho. Opacidades periféricas retractiles ambos vértices pulmonares. Corazón de tamaño normal.
Impresión diagnóstica: Masa pulmonar en LID compatible con neoplasia broncogenica, implantes secundarios pulmonares. Gran nódulo tiroideo izquierdo parcialmente intratorácico.